HALLAZGOS:
Árbol traqueo-bronquial principal permeable. Pulmones adecuadamente insuflados, sin imágenes de condensación ni nódulos. No se identifica derrame pleural ni neumotórax. Corazón de tamaño normal, sin derrame pericárdico. Grandes vasos mediastínicos de trayecto y calibre normales. Placas de ateroma calcificadas parietales aórticas. Leve dilatación de arterias bronquiales hasta 3 mm. No se observan linfonodos mediastínicos, hiliares ni axilares aumentados de tamaño. Esqueleto torácico sin lesiones infiltrativas ni traumáticas. Foco de enostosis en cuarto arco costal anterior derecho.

IMPRESIÓN DIAGNÓSTICA:
Examen sin evidencias de diseminación torácica. Ateromatosis aórtica. Leve dilatación de arterias bronquiales.